Hallazgos: Árbol traqueo-bronquial principal permeable. Pulmones hipoinsuflados. No se observan focos de condensación ni nódulos mayores a 5 mm. Leve derrame pleural bilateral homogéneo y sin signos de loculación, con atelectasias parciales de ambos lóbulos inferiores. Grandes vasos mediastínicos de trayecto calibre normales. Corazón de tamaño normal. Pericardio sin alteraciones. No se observan linfonodos mediastínicos mayores 10 mm. Esqueleto óseo sin lesiones traumáticas ni destructivas. Leve cantidad neumomediastino, mayor en la región periesofágica adyacente al hiato, sin evidencia de colecciones líquidas y sin cambios inflamatorios del tejido adiposo. Anastomosis esófago-yeyunal.
Impresión: Leve neumomediastino. Leve de derrame pleural bilateral que determina atelectasias pasivas basales bilaterales.